Informe de TC de tórax
Hallazgos: Árbol traqueo-bronquial principal permeable. No se observan imágenes de condensación ni nódulos mayores de 5mm. Pequeñas bandas atelectásicas en lóbulos inferiores. Superficies pleurales y pericardio sin alteraciones. Corazón de tamaño normal. Grandes vasos mediastínicos de trayecto y calibre normales. No se observan linfonodos mediastínicos aumentados de tamaño. Esqueleto torácico sin lesiones infiltrativas evidentes. Nódulo de mama derecha de 18 mm que debe corresponder a la lesión neoplásica conocida.
Impresión: Examen sin evidencia de diseminación intratoracica.